Descripción de hallazgos: Árbol traqueo bronquial principal permeable. No se observa imágenes de condensación ni nódulos mayores de 4 mm. Superficies pleurales y pericardio sin alteraciones. Corazón de tamaño normal. Grandes vasos mediastínicos de calibre y trayecto habituales. No se identifica linfonodos mediastínicos aumentados de tamaño. Pequeña hernia hiatal por deslizamiento. No se identifica lesiones óseas infiltrativas. Escaso tejido tímico en mediastino anterior. Hernias diafragmáticas posteriores con contenido adiposo.
Impresión: Examen sin evidencias de diseminación intratorácica de primario conocido. Pequeña hermia hiatal.